HALLAZGOS:
Árbol tráqueo-bronquial principal permeable. Grandes vasos mediastínicos de trayecto y calibre normal. En el ápice del pulmon derecho se identifica un nódulo, de 4 mm, bien delimitado. Pequeños nódulos pulmonares calcificados, el mayor de 2mm, de aspecto benigno. Atelectasias basales bilaterales. Enfisema paraseptal. No se observa derrame pleural. No se observa linfonodos mediastínicos aumentados de tamaño. Corazón de tamaño normal.

IMPRESIÓN:
Pequeño nódulo pulmonar de aspecto indeterminado.